Informe de TC de tórax
Hallazgos: Árbol traqueo-bronquial principal permeable. No se observan imágenes de condensación ni nódulos sospechosos. Tenues opacidades centrolobulillares en lóbulos superiores. Nódulo en vidrio esmerilado puro de 5 mm en lóbulo superior derecho (imagen 93). Superficies pleurales y pericardio sin alteraciones. No se observa derrame pleural Corazón de tamaño normal. Grandes vasos mediastínicos de trayecto y calibre normales. No se observan linfonodos mediastínicos aumentados de tamaño. Esqueleto torácico sin lesiones de aspecto agresivo.
Impresión: Signos de bronquiolitis respiratoria. Nódulo pulmonar sub sólido del lóbulo superior derecho, se sugiere controlar.